Hallazgos:
Tráquea y bronquios principales permeables. Persiste el engrosamiento bronquial difuso bilateral. Bronquiectasias cilíndricas en segmentos basales derechos sin cambios. Focos en vidrio esmerilado de predominio periférico en ambos lóbulos superiores y en segmento basal posterior del lóbulo inferior derecho. Se han resuelto los nódulos descritos en estudio previo. No se aprecian nódulos sospechosos. Escasos quistes aéreos parietales en língula, posiblemente enfisematosos. Superficies pleurales y pericardio sin alteraciones. Corazón de tamaño normal. Pequeñas adenopatías de origen del hilio derecho y subcarinales de hasta 11 mm. Grandes vasos mediastínicos de trayecto y calibre normal. Calcificaciones parietales en aorta, vasos supraórticos y coronarios. Esqueleto torácico sin lesiones infiltrativas evidentes. Espondilosis dorsal.

Impresión diagnóstica:
Dado antecedentes, los hallazgos pulmonares son altamente sospechosos de neumonía Covid 19. Bronquiectasias del LID. Ateromatosis aortocoronaria y de vasos supraórticos.